TC de tórax

Hallazgos:
Examen técnicamente adecuado, con buena opacificación de la arteria pulmonar y sus ramas. No se observan defectos de llene en el árbol arterial pulmonar compatibles con trombos. Tronco de la arteria pulmonar de 26 mm de diámetro. Cámaras cardiacas de tamaño conservado, con relación VD/VI < 1. Placa hipodensa y con calcificación parietal en el tercio proximal de la arteria subclavia izquierda, que no genera estenosis significativa. Resto de grandes vasos mediastínicos sin alteraciones. No se observan linfonodos mediastínicos aumentados de tamaño. Superficies pleurales y pericardio sin alteraciones. Árbol traqueo-bronquial principal permeable. No se observa imágenes de condensación. Fino retículo periférico periférico en segmento posterior del lóbulo superior derecho y basal del lóbulo inferior derecho. Nódulo subpleural de 4 mm en segmento basal lateral del lóbulo inferior izquierdo Nódulos paracisurales derechos de 5 mm, con aspecto de linfonodo. Atelectasias subsegmentarias en ambos lóbulos inferiores. Esqueleto torácico sin lesiones traumáticas ni infiltrativas evidentes. Nódulo hipodenso en lóbulo tiroideo derecho de 8 mm.

Impresión:
Examen sin evidencias de tromboembolismo pulmonar en este estudio. Mínimo retículo periférico que podría corresponder a incipientes signos de enfermedad pulmonar intersticial. Nódulo pulmonar izquierdo de aspecto inespecífico. Ateromatosis de arteria subclavia izquierda. Nódulo tiroideo derecho.